INFORME DE TC DE TÓRAX
HALLAZGOS: Árbol tráqueo-bronquial principal permeable. Grandes vasos mediastínicos de trayecto y calibre normal. Tenues focos peribronquiales en LSD con densidad en vidrio esmerilado, no evidentes en estudio previo. Pulmones bien insuflados, sin imágenes de condensación ni nódulos. No se observa derrame pleural. No se observa linfonodos mediastínicos aumentados de tamaño. Ateroma leve del arco aortico. Corazón de tamaño normal.
IMPRESIÓN: Tenues focos inflamatorios LSD. INFORME PACIENTE PROTOCOLO SEGÚN RECIST LESIONES TARGET : no hay. LESIONES NO TARGET: No LESIONES NUEVAS No.